Descripción de hallazgos: Árbol traqueobronquial principal permeable. Engrosamiento septal liso interlobulillar en lóbulo inferior derecho, similar a estudio previo. Sin focos de condensación. Bandas atelectásicas subsegmentarias en lóbulo medio y lóbulo inferior derecho. Se ha retirado ambos tubos pleurales derechos. Derrame pleural laminar derecho, de menor cuantía. Menor cuantía de neumotórax derecho, actualmente mínimo. Ha disminuido el derrame pericárdico, es de leve cuantía. Se ha retirado los tubos de drenaje mediastínicos. Persiste leve cantidad de líquido y burbujas de gas en el mediastino anterior paracardíaco derecho. Persiste adenopatía hiliar derecha, sin variación significativa. Mínimo enfisema de partes blandas en hemitórax derecho. Se ha retirado drenaje cervical. Catéter venoso derecho con extremo distal en unión cavo atrial. Persiste neumoperitoneo, de menor cuantía que en estudio previo.
Impresión diagnóstica: Control de mediastinitis, con presencia de líquido y burbujas de gas en mediastino anterior, sin variación. Neumoperitoneo y neumotórax derecho, de menor cuantía que en estudio previo. Derrame pleural derecho laminar. Disminución del derrame pericárdico. El resto del estudio sin cambios significativos.